TC de tórax

Hallazgos:
Se logra adecuado contraste a nivel de arteria pulmonar y sus ramas segmentarias. se identifican defectos de llene endoluminales compatibles con trombos en arteria pulmonar derecha con extensión hacia sus ramas segmentarias; tambien en ramas segmentarias inferiores izquierdas y lingulares. Arteria pulmonar de calibre normal, mide hasta 27 mm de diámetro máximo. La relación ventrículo derecho - ventrículo izquierdo es menor a 1 y no se observa desviación del tabique interventricular hacia la izquierda. Aorta torácica, troncos arteriales supra aórticos y arteria pulmonar de calibre normales y permeables. Placas ateromatosas cálcicas aórticas, de predominio en el arco. Corazón de tamaño normal, sin derrame pericardico. Árbol tráqueo-bronquial principal de calibre normal y permeable. Pulmones bien insuflados, sin condensación ni nódulos. No hay signos neumotórax. Leve derrame pleural bilateral, de predominio derecho, asociado a atelectasia pasivas bibasales. No se observa linfonodos mediastínicos mayores a 10 mm. Hernia hiatal.

Impresión:
Tromboembolismo pulmonar arteria pulmonar derecha con extensión a sus ramas segmentarias y en ramas segmentarias inferiores izquierdas y lingulares. Leve derrame pleural bilateral mayor a derecha, asociado a atelectasias bibasales. Hernia hiatal.